INFORME DE TC DE TÓRAX

HALLAZGOS:
Derrame pleural leve a moderado a derecha y laminar a izquierda, con atelectasia pasiva de los segmentos posterior y basal posterior del LID y de segmentos basales del LII. Engrosamiento peribronquial, de cisuras y de septos interlobulillares. Grande vasos de calibre conservado. La arteria pulmonar mide 25 mm, la aorta ascendente 28 mm y la descendente 26 mm. Calcificaciones parietales aorticas y parietales. Corazón aumentado de tamaño. Pericardio sin alteraciones. Linfonodo paratraqueal derecho levemente aumentado de tamaño, mide 9 mm de diámetro menor. No se observan linfonodos mayores de 10 mm. Estructura ósea sin alteraciones significativas. Vesícula biliar con contenido hipodenso.

IMPRESIÓN:
Signos de edema pulmonar. Derrame pleural bilateral, mayor a derecha. Cardiomegalia. Ateromatosis calcica de aorta y arterias coronarias. Signos de colelitiasis.